Informe de TC de tórax
Hallazgos: Los nódulos en control en estudio previos permanecen estables. Han aumentado de tamaño al menos cuatro pequeños nódulos pulmonares, uno en el segmento apical del LSD que medía 4 mm y actualmente mide 7, otro en el segmento basal anterior del LID que medía 2.6 mm y mide 6 mm. Uno del segmento apicoposterior del LSI que medía 2 mmm y mide 3 mm y por último un nódulo subpleural del segmento superior del LII que medía 4 mm y mide 6 mm. No se observan focos de condensación. Superficies pleurales normales. Grandes vasos de trayecto y calibre conservado. Corazón de tamaño normal. Linfonodos mediastínicos sin alteraciones.
Impresión diagnóstica: Aumento de tamaño de algunos de los nódulos pulmonares visibles en estudios previos.